Hallazgos:
Examen técnicamente adecuado, con buena opacificación de la arteria pulmonar y sus ramas. No se observan defectos de llene en el árbol arterial pulmonar compatibles con trombos. Tronco de la arteria pulmonar de 26 mm de diámetro. Corazón aumentado de tamaño a expensas de las cámaras izquierdas, con relación VD/VI < 1. Grandes vasos mediastínicos de trayecto calibre normales. Ateromatosis aortocoronaria y de vasos supraaórticos. No se observan linfonodos mediastínicos mayores de 10 mm en su eje menor. Derrame pleural bilateral moderado, mayor derecha. Árbol traqueo-bronquial principal permeable. Extenso vidrio esmerilado bilateral de predominio central en todos los lóbulos derechos y segmento anterior del lóbulo superior izquierdo. Se asocia a discreto engrosamiento septal liso. Imágenes de condensación - atelectasia en ambas bases pulmonares. Cambios degenerativos en columna dorsal.

Impresión diagnóstica:
Examen sin evidencias de tromboembolismo pulmonar. Extenso vidrio esmerilado bilateral, mayor derecha, asociado a discreto engrosamiento septal liso. Considerar dentro de los diagnósticos diferenciales edema pulmonar agudo y patología inflamatoria - infecciosa. Derrame pleural bilateral, mayor a derecha. Cardiomegalia. Ateromatosis aortocoronaria y de vasos supraaórticos.